Descripción de hallazgos: Vía aérea principal permeable. Tubo traqueal a 27 mm de la carina. Secreciones en el lumen de la tráquea y bronquio lobar inferior izquierdo, que se encuentra ocluido. Condensación y atelectasia que compromete totalmente el lóbulo inferior izquierdo y gran parte del lóbulo inferior derecho. No se identifica nódulos pulmonares sospechosos. Derrame pleural laminar derecho y leve izquierdo. No se observa neumotórax. Grandes vasos del mediastino de calibre conservado. Catéter yugular interno izquierdo con extremo distal en vena cava superior. Corazón de tamaño normal. No se observa derrame pericárdico. Linfonodos mediastínicos de tamaño conservado. Sonda enteral avanzada a estómago. Esqueleto torácico sin lesiones traumáticas o infiltrativas.
Impresión: Condensación y atelectasia de lóbulos inferiores, con signos de obstrucción bronquial por secreciones a derecha. Derrame pleural leve izquierdo y laminar derecho.